HALLAZGOS: Árbol traqueo-bronquial principal permeable. Lobectomía inferior izquierda. Pulmones adecuadamente insuflados, no se observa imágenes de condensación. Nódulos del segmento anterior del LSD (imágenes 103, 109 y 122), y nódulo calcificado de 5 mm (imagen 114) del segmento basal posterior del LSD, similares a examen anterior. Nódulo en vidrio esmerilado de 8 mm en segmento basal posterior del LID (imagen 249), sin aumento de tamaño significativo. En pulmón izquierdo se observa nódulo de 6 mm en LSI (imagen 165), y nódulo parcialmente calcificado de 4 mm (imagen 190), ambos sin cambios significativos. Algunos enfisemas de aspecto buloso, aislados. Superficies pleurales y pericardio sin alteraciones. Corazón de tamaño normal. Grandes vasos mediastínicos de trayecto y calibre normales. Calcificaciones aortica y coronaria. No se observan linfonodos mediastínicos aumentados de tamaño. Esqueleto torácico sin lesiones traumáticas ni infiltrativas evidentes.
IMPRESIÓN: Múltiples nódulos pulmonares bilaterales sin cambios significativos respecto a examen anterior.